TC de tórax
Descripción de hallazgos: Árbol tráqueo-bronquial principal permeable. Pulmones sin imágenes de condensación. Pequeños nódulos sólidos de 3 mm en ambos lóbulos superiores, sin cambios significativos desde el año 2012. Superficies pleural y pericárdica sin alteraciones. Linfonodos paraesofágicos inferiores de hasta 10 mm. Corazón de tamaño normal. Grandes vasos mediastínicos de trayecto y calibre normal. Leve cantidad de tejido tímico en mediastino anterior, posiblemente por hiperplasia Se ha retirado el catéter de QMT.
Impresión diagnóstica: Pequeños nódulos sólidos en ambos lóbulos superiores, sin cambios desde Agosto de 2012, por lo tanto, de comportamiento benigno.